TC de tórax

Hallazgos:
Examen técnicamente adecuado, con buena opacificación de la arteria pulmonar y de sus ramas principales. No se identifican defectos de llene en el árbol arterial pulmonar sugerentes de trombos. Tronco de la arteria pulmonar de calibre normal, mide 29mm. Cámaras cardíacas de tamaño normal, con relación VD /VI menor de 1. Restantes grandes vasos mediastínicos de calibre y trayecto conservados. Superficies pleurales y pericardio sin alteraciones. Tráquea y bronquios principales permeables. No se observan imágenes de condensación ni nódulos pulmonares sospechosos. Discreta banda atelectásica subsegmentaria basal posterior derecha. Linfonodos mediastínicos de tamaño normal.. No se identifican lesiones óseas agresivas en esqueleto torácico.

Impresión:
Examen sin evidencia tromboembolismo pulmonar.